Hallazgos:
Árbol traqueo-bronquial principal permeable. No se observan imágenes de condensación. Fino retículo subpleural periférica el aspecto anterior de la región apical del lóbulo superior izquierdo, posiblemente post actínico incipiente. Dos pequeños nódulos pulmonares sub sólidos en el segmento apical del lóbulo superior derecho de hasta 3 mm (imágenes 50 y 70), sin cambios respecto a estudio previo disponible. No han aparecido nuevos nódulos pulmonares. Corazón de tamaño normal. Superficies pleurales y pericardio sin alteraciones. Grandes vasos mediastínicos permeables, de calibre normal. No se observan linfonodos mediastínicos ni axilares aumentados de tamaño. Cadenas mamarias internas sin adenopatías evidentes. Lesión esclerótica en cuerpo vertebral de T3 y pequeña lesión lítica en cuerpo de T5, ambas visualizadas en examen previo y que impresionan sin cambios significativos. Aumento de tamaño del lóbulo tiroideo izquierdo, con presencia de nódulos hipodensos similar respecto a examen previo. Nódulo mamario derecho denso de 7 mm, que ha aumentado de tamaño con respecto estudio previo.

Impresión diagnóstica:
Pequeño nódulos pulmonares sub sólidos en el lóbulo superior derecho, indeterminados, estables en tamaño. Leve aumento de tamaño de un pequeño nódulo en mama derecha, que se sugiere estudiar dirigidamente. Pequeña lesión esclerótica y otra lítica en cuerpos vertebrales, sin cambios. Bocio nodular.